TOMOGRAFÍA COMPUTADA DE TÓRAX
HALLAZGOS: Examen técnicamente adecuado, con buena opacificación de la arteria pulmonar y sus ramas. No se observan defectos de llene en el árbol arterial pulmonar compatibles con trombos. Tronco de la arteria pulmonar de 21 mm de diámetro. Cámaras cardiacas de tamaño conservado, con relación VD/VI < 1. Grandes vasos mediastínicos de calibre normal. Algunas placas calcificadas aórticas en porción sinusal, arco aórtico y porción descendente. Placa calcificada en arteria subclavia izquierda. No se observan linfonodos mediastínicos mayores de 10 mm. Superficie pleural y pericardio sin alteraciones. Árbol traqueo bronquial principal permeable. Escasas secreciones en bronquio fuente derecho. Bronquiectasia por tracción en lóbulo inferior derecho. Pulmones sin imágenes de condensación ni nódulos sospechosos. Pequeño nódulo calcificado en lóbulo inferior izquierdo, benigno. Finas bandas atelectásicas basal derecha y en língula. Esqueleto torácico sin lesiones infiltrativas ni destructivas evidentes. Pequeña hernia hiatal por deslizamiento.
IMPRESIÓN DIAGNÓSTICA: Examen sin evidencias de tromboembolismo pulmonar. Ateromatosis aórtica y de vasos supraaórticos.